Informe de TC de tórax
Antecedentes: Sospecha de tromboembolismo pulmonar, taquicardia, sepsis, inmovilización prolongada. Se compara con tomografía del 30 de marzo de 2017.
Descripción de hallazgos: Examen limitado por artefacto de movimiento cardíaco y respiratorio. En estas condiciones, no se observa defectos de llene en las ramas principales de la arteria pulmonar sugerentes de trombos. Tronco arterial pulmonar de calibre normal. Cámaras cardíacas de tamaño conservado. No se observa derrame pericárdico. Aorta torácica de calibre normal, permeable. Las venas del cuello no son valorables en esta adquisición angiográfica pulmonar. No se observa adenopatías mediastínicas. No se observa derrame pleural. Vía aérea principal permeable. No se observa focos de condensación ni nódulos pulmonares sospechosos. Atelectasias subsegmentarias basales derechas, de aspecto residual. Tiroides difusamente aumentada de tamaño. Esqueleto torácico sin lesiones destructivas. Gastrostomía. Hepatoesplenomegalia.
Impresión: Sin evidencias de tromboembolismo pulmonar.